Tomografía computada de tórax

Descripción de hallazgos:
Vía aérea central principal permeable. Artefacto de movimiento respiratorio e hipoinsuflación, que limita parcialmente la evaluación. En este contexto se observan focos de condensación y en vidrio esmerilado bilaterales, de distribución predominante peribronquial, que comprometen principalmente ambos lóbulos superiores, identificando también algunos focos en ambos lóbulos inferiores. Nódulo pulmonar calcificado izquierdo, benigno. Leve engrosamiento septal liso y de las cisuras. Aorta torácica de calibre conservado. Placas ateromatosas calcificadas aórticas y en vasos supra aórticos. Tronco de la arteria pulmonar de 30 mm con relación arteria pulmonar / aorta menor de 1. Mínima cantidad líquido pericárdico. Leve a moderado derrame pleural izquierdo y leve a derecha, ambos de densidad líquida. Atelectasia parcial del lóbulo medio, de los segmentos superior y basal posterior del lóbulo inferior izquierdo y subsegmentarias en língula y lóbulo inferior derecho. Corazón aumentado de tamaño. Calcificaciones en vasos coronarios. No identifico linfonodos mediastínicos mayores de 10 mm. Algunos linfonodos prevasculares de hasta 6 mm. Esqueleto torácico sin lesiones agresivas evidentes. Aumento de tamaño de la glándula tiroides, con nódulos de hasta 20 mm a derecha.

Impresión:
Múltiples focos de condensación bilaterales, de posible origen inflamatorio infeccioso. Cardiomegalia y signos de congestión pulmonar. Derrame pleural bilateral, siendo de leve a moderado a izquierda. Ateromatosis aortocoronaria y de vasos supraaórticos. Bocio multinodular.